TC de tórax

Hallazgos:
Árbol traqueo-bronquial principal permeable. Engrosamiento bronquial bilateral. Pulmones bien insuflados, sin imágenes de condensación. Bandas atelectásicas subsegmentarias basales. Discretos cambios inflamatorios peribronquiales en el LSD. Superficies pleurales y pericardio sin alteraciones. Grandes vasos mediastínicos sin alteraciones. Calcificaciones parietales aórticas y de arterias coronarias. Linfonodos mediastínicos de tamaño normal. Esqueleto toráxico sin lesiones.

Impresión diagnóstica:
Signos inflamatorios bronquiales. Bandas atelectásicas basales. Aterosclerosis aórtica y coronaria.